Informe de TC de tórax

Descripción de hallazgos:
Raíz aórtica de morfología bicúpide, con leve engrosamiento y calcificación de los velos especialmente la comisura posterior. El anillo valvular mide 28 mm, senos de Valsalva 43 mm y unión seno tubular 38 mm. La aorta ascendente tiene un calibre aproximado de 36 mm, no presenta dilataciones. El arco aórtico presenta un diámetro de 32 mm, con origen convencional de los troncos supra-aórticos. Aorta descendente de calibre normal, sin cambios ateromatosos. Arterias coronarias de origen convencional en los senos correspondientes, presentan placas calcificadas finas en el segmento proximal de la arteria descendente anterior y circunfleja. La arteria pulmonar tiene un calibre de 24 mm en el tronco, con adecuada permeabilidad de las ramas. El drenaje venoso pulmonar es normal.

Impresión:
Control de válvula aórtica bicúspide, con leve a moderada esclerosis de los velos valvulares. Discreta dilatación de la raíz aórtica de predominio en la porción sinusal. Aorta ascendente de calibre normal.